INFORME DE TC DE TÓRAX

HALLAZGOS:
Examen técnicamente adecuado. Aorta torácica de calibre normal, con extenso compromiso por placas ateromatosas parietales en su mayoría calcificadas. En aorta descendente se aprecia una placa úlcerada de 4 mm de profundidad, ya conocida, sin cambios con respecto a examen previo. No hay evidencia de un hematoma intramural actualmente. La arteria subclavia izquierda presenta una estenosis morfológica mayor al 50%, sin cambios significativos. Arterias coronarias con calcificaciones. No se observan defectos de llene en el árbol arterial pulmonar principal compatibles con trombos. Tronco de la arteria pulmonar de 24 mm de diámetro. Cámaras cardiacas de tamaño conservado, con adecuada relación VD/VI < 1. Linfonodos mediastínicos subcarinal e hiliares derechos calcificados. No se observan linfonodos mediastínicos mayores de 10 mm. Pericardio sin alteraciones. Pequeña calcificación pleural de la pared anterior derecha, resto de la superficie pleural sin alteraciones. Árbol traqueo-bronquial principal permeable. Pulmones poco insuflados. Aumento de las densidades reticulares gruesas descritas en examen previo, mantienen su distribución predominantemente subpleural posterior y basal, asociadas a bronquiectasias por tracción y un quiste subpleural basal izquierdo de 19 mm. Enfisema centrolobulillar en lóbulos superiores. Nódulo sólido de 3 mm del LSD, sin cambios. Esqueleto torácico sin lesiones óseas destructivas.

IMPRESIÓN DIAGNÓSTICA:
Extensa enfermedad ateromatosa de la aorta torácica y vasos supra-aórticos con signos sugerentes de una ulcera penetrante en placa parietal del segmento descendente intratorácico, sin cambios significativos con respecto a examen previo. Ateromatosis mixta de la arteria subclavia derecha con estenosis significativa mayor al 50% . Leve aumento del compromiso parenquimatoso pulmonar basal, los cuales son sugerentes de enfermedad pulmonar difusa con patrón de posible UIP. Enfisema centrolobulillar. Sonda enteral cursando por esófago con extremo distal en estómago.